INFORME DE TC DE TÓRAX

HALLAZGOS:
Vía aérea central permeable. No se observa focos de condensación ni nódulos sospechosos. Algunos nódulos calcificados pulmonares derechos de hasta 4 mm, benignos. Superficies pleurales sin alteraciones. Corazón de tamaño normal. Pericardio fino. Grandes vasos mediastínicos de calibre normal. No se observa adenopatías mediastínicas. Linfonodos calcificados hiliares derechos. Aumento de tamaño del lóbulo tiroideo derecho con leve extensión al mediastino prevascular derecho. No se observa lesiones óseas destructivas. Pequeña imagen hipodensa hepática izquierda de aspecto quístico. Pequeña lesión exofítica renal derecha de 6 mm, no caracterizable en este estudio sin contraste, sin cambio respecto a Pielotc de 2017.

IMPRESIÓN DIAGNÓSTICA:
Sin evidencia de diseminación torácica. Leve aumento de tamaño del lóbulo tiroideo derecho.